Hallazgos: Árbol traqueo bronquial principal permeable. Discreta dilatación bronquial cilíndrica bibasal. No se observa focos de condensación. No se observan nódulos pulmonares sospechosos. No se observa derrame pleural. Grandes vasos de trayecto y calibre normales. Calcificaciones en arco aórtico y aorta descendente. Corazón de tamaño normal. Pericardio sin alteraciones. Linfonodos calcificados subcarinal y en el hilio izquierdo. No se identificaron adenopatías. Cambios degenerativos de la columna dorsal. No se observan lesiones óseas traumáticas o destructivas.
Impresión: Ateromatosis aórtica.